INFORME DE TC DE TÓRAX

HALLAZGOS:
Árbol traqueo-bronquial principal permeable. Pulmones adecuadamente insuflados, no se observan focos de condensación ni nódulos pulmonares mayores de 4 mm. Pequeño quiste pulmonar en el lóbulo medio, paracisural de 7 mm (imagen 146) superficies pleurales y pericardicas sin alteraciones. Aumento de tamaño de la aurícula izquierda. Resto de las cavidades cardíacas impresionan de tamaño normal. Calcificación parcial de la válvula mitral. Grandes vasos mediastínicos de trayecto y calibre conservados. No se observan linfonodos mediastínicos mayores de 10 mm de diámetro menor. Pequeña hernia hiatal por deslizamiento. No se observan lesiones traumáticas ni destructivas evidentes en el esqueleto torácico. Cambios degenerativos de la columna vertebral.

IMPRESIÓN:
Sin evidencia de diseminación torácica. Aumento de tamaño de la aurícula izquierda, calcificación mitral leve. Cambios degenerativos de la columna vertebral. Pequeña hernia hiatal.